TC DE TÓRAX
HALLAZGOS: Aorta torácica de calibre y trayecto conservados en todos sus segmentos. Válvula aórtica tricúspide. No se identifica imágenes de disección, estenosis ni dilataciones aneurismáticas. Tronco de la arteria pulmonar de 28 mm de diámetro. Corazón aumentado de tamaño, de predominio en los atrios. Adenopatía paratraqueal inferior derecha de 11 mm. Superficies pleurales y pericardio sin alteraciones. Árbol traqueo-bronquial principal permeable. No se identifica imágenes de condensación ni nódulos sospechosos. Atelectasias subsegmentarias bibasales y del segmento lateral del lóbulo medio. Espondilosis dorsal. Pequeña imagen esclerótica en el arco posterior de la séptima costilla izquierda, sugerente de foco de enostosis. Los segmentos abdominales visibles se identifica una imagen hipovascular hepática del segmento VI, de 33 mm de diámetro mayor, con una calcificación excéntrica. Vesícula distendida, de pared engrosada en forma difusa, asociado a leve cantidad líquido perivesicular. Nódulo suprarrenal izquierdo de 12 mm y 76 UH. Hernia hiatal. Divertículos de colon no complicados.
IMPRESIÓN: Estudio angiográfico sin hallazgos de significado patológico. Cardiomegalia. Atelectasias subsegmentarias bibasales y un segmento lateral del lóbulo medio. Adenopatía paratraqueal inferior derecha, de naturaleza indeterminada. Engrosamiento parietal vesicular difuso, con leve cantidad de líquido perivesicular, que se sugiere evaluar en forma dirigida. Nódulo suprarrenal izquierdo de naturaleza indeterminada. Restantes alteraciones fueron descritas en los hallazgos.